Informe de TC de tórax

Hallazgos:
Árbol traqueo-bronquial principal permeable. Ha aparecido un foco de condensación con broncograma aéreo y leve disminución de volumen en los segmentos basales del lóbulo inferior derecho. Además se observa opacidad focal en vidrio esmerilado en el segmento posterobasal del lóbulo inferior izquierdo. Ha aparecido un nódulo de 4 mm en el segmento lateral del lóbulo medio derecho. Resto de nódulos descritos en examen previo, sin cambios. Superficies pleurales y pericardio sin alteraciones. Corazón de tamaño normal. Grandes vasos mediastínicos de trayecto y calibre normales. No se observan linfonodos mediastínicos aumentados de tamaño. Discopatía degenerativa a nivel de T9-T12 Pequeños nódulos tiroideos menores de 10 mm.

Impresión:
Foco de condensación en los segmentos basales del LID y opacidad en vidrio esmerilado de probable etiología inflamatorio-infeccioso. Pequeños nódulos pulmonares de naturaleza indeterminada.